TC de tórax
Hallazgos: Árbol traqueo bronquial principal permeable. No se observan imágenes de condensación, derrame pleural ni neumotórax. Nódulo de 4 mm en segmento superior del lóbulo inferior derecho (imagen 78). Nódulo de 2 mm en segmento basal lateral del lóbulo inferior derecho (imagen 88). Nódulo de 3 mm en segmento basal lateral del lóbulo inferior izquierdo (imagen 86). Grandes vasos mediastínicos de trayecto y calibre conservados. No se observan linfonodos mediastínicos aumentados de tamaño. Corazón de tamaño normal.
Impresión: Pequeños nódulos pulmonares bilaterales de naturaleza indeterminada.